INFORME DE TC DE TÓRAX

HALLAZGOS:
Vía aérea principal permeable. Atelectasias subsegmentarias basales derechas. No se identifica focos de condensación ni nódulos pulmonares mayores de 6 mm. Escaso derrame pleural derecho. No se observa derrame pleural izquierdo. Corazón de tamaño normal. Leve derrame pericárdico. Grandes vasos mediastínicos de trayecto y calibre normales. No se observan linfonodos mediastínicos aumentados de tamaño. Esqueleto torácico sin lesiones infiltrativas.

IMPRESIÓN:
Atelectasias subsegmentarias basales derechas asociadas a escaso derrame pleural ipsilateral. Leve derrame pericárdico.